DESCRIPCIÓN DE HALLAZGOS:
Árbol traqueo-bronquial principal permeable. Pulmones adecuadamente insuflados, con enfisema centrolobulillar y paraseptal de predominio en lóbulos superiores, sin imágenes de condensación ni nódulos sospechosos. Bandas atelectásicas bibasales. Superficies pleurales y pericardio sin alteraciones. Corazón de tamaño normal. Grandes vasos mediastínicos de trayecto y calibre normales. Ateromatosis calcificada de arco aórtico, aorta descenderte, vasos coronarios y vasos supra-aórticos. No se observan linfonodos mediastínicos aumentados de tamaño. Esqueleto torácico sin lesiones significativas.

IMPRESIÓN DIAGNÓSTICA:
Enfisema centrolobulillar y paraseptal de predominio en lóbulos superiores Ateromatosis aórtica y coronaria.